TC DE TÓRAX
HALLAZGOS: Examen técnicamente limitado por artefacto de movimiento. Árbol tráqueo-bronquial principal de calibre normal y permeable. Pulmones bien insuflados. Enfisema centrolobulillar. Bronquiectasia cilíndricas y engrosamiento peribronquial asociadas a opacidades de relleno alveolar multifocal, de mayor cuantía en base izquierda, asociado a áreas de árbol en brote. No hay derrame pleural ni neumotórax. Aorta toráxica, troncos arteriales supra aorticos y arteria pulmonar de calibre normales Corazón de tamaño normal, sin derrame pericardico. Linfonodos aumentados de tamaño en ventana aorto pulmonar de hasta 12 mm.
IMPRESIÓN DIAGNÓSTICA: Condensaciones multifocales de predominio en base izquierda asociado a bronquiectasias Cilíndricas, considerar dentro de los diagnósticos a neumonia multifocal , parece menos probable un carcinoma broquioalveolar. Controlar una vez resuelto el cuadro agudo . Enfisema centrolobulillar.